Tomografía computada de tórax

Hallazgos:
Árbol tráqueo-bronquial principal permeable. Grandes vasos mediastínicos de trayecto y calibre normal. Disminución de los micronódulos focales de distribución peri linfática en el segmento apico posterior del lóbulo superior izquierdo y apical del lóbulo superior derecho. No se han agregado nuevas lesiones pulmonares. No se observa derrame pleural. Linfonodos mediastinicos de tamaño dentro de rangos normales, sin cambios con respecto a examen previo. Corazón de tamaño normal. El pericardio se observa discretamente engrosado

Impresión:
Disminución del compromiso micronodular pulmonar.